TC de tórax
Hallazgos: Vena cava superior permeable. El tronco de arteria pulmonar tiene un diámetro de 32 mm, y la aorta ascendente 31,9 mm. No se demostró defectos que sugieran tromboembolismo, corazón de tamaño normal, hipertrofia concéntrica del VI, no hay dilatación de VD. Leve calcificación de válvula aórtica, calcificación de arterias coronarias. Aorta torácica de calibre normal con calcificación ateromatosa leve del arco. Lipomatosis mediastínica, no observo adenopatías. No hay derrame pleural ni derrame pericárdico. Catéter doble lumen subclavio izquierdo con extremo en vena cava superior, vía venosa por vía periférica de extremo superior derecha con su extremo en la vena cava superior. Sonda enteral con extremo dirigido a abdomen. Cánula de traqueostomía bien posicionada, parénquima pulmonar escasamente insuflado, presentando opacidades parcheadas en vidrio esmerilado, posiblemente de carácter hipoventilatorio , aunque no se puede descartar otra etiología.
Impresión: Examen negativo para tromboembolismo pulmonar. Opacidad pulmonar difusa atribuible a escasa insuflación. Ateromatosis aortocoronaria. Hipertrofia concéntrica del VI. Signos de hipertensión pulmonar.